TC DE TÓRAX

HALLAZGOS:
Árbol tráqueo-bronquial principal permeable. Grandes vasos mediastínicos de trayecto y calibre normal. Tronco de de arteria pulmonar de calibre normal, mide 25mm. Pulmones bien insuflados, sin imágenes de condensación. Nódulo sólido de 5mm en el segmento basal lateral del LID, de bordes bien definidos, que realza tras la administración del medio de contraste. Pequeño linfonodo para cisural en LM. No se observa derrame pleural. No se observa linfonodos mediastínicos aumentados de tamaño. Corazón de tamaño normal. No se observa derrame pericardico.

IMPRESIÓN:
Nódulo sólido en el segmento basal lateral del LID, de naturaleza indeterminada.